HALLAZGOS: Vía aérea principal permeable. Focos de condensación y vidrio esmerilado periféricos bilaterales, algunos de morfología redondeada, que comprometen todos los lóbulos pulmonares, con predominio basal. No se observa derrame pleural ni neumotórax. Grandes vasos mediastínicos de calibre normal. Ateromatosis aórtica y de vasos supraaórticos. Corazón de tamaño normal. No se observa derrame pericárdico. Ateromatosis coronaria. Adenopatía aortopulmonar de 10 mm. No se aprecian lesiones óseas de carácter agresivo. Fractura antigua del tercio medio de la clavícula derecha.
IMPRESIÓN: Neumonía multifocal, con patrón altamente sugerente de COVID-19. Adenopatía mediastínica, posiblemente reactiva. Ateromatosis aortocoronaria y de vasos supraaórticos. Fractura antigua de la clavícula derecha.